TOMOGRAFÍA COMPUTADA DE TÓRAX

HALLAZGOS:
Árbol traqueo bronquial principal permeable. Nódulo sólido de 5 mm de diámetro en el segmento basal lateral del lóbulo inferior derecho, que no ha presentado cambios respecto a exámenes anteriores. Numerosos nódulos pulmonares calcificados (6), menores de 4 mm, presentes en todos los lóbulos pulmonares. Grandes vasos mediastínicos de calibre y trayecto normal. No se observan linfonodos aumentados de tamaño. Superficies pleurales y pericárdicas sin alteraciones. No se observa derrame pleural. Esqueleto torácico sin lesiones. Lesión hipodensa hepática sin cambios respecto a exámenes previos.

IMPRESIÓN:
Nódulo pulmonar sólido de 5 mm de diámetro de naturaleza indeterminada, sin cambios respecto a exámenes previos. Nódulos pulmonares calcificados de aspecto benigno. Lesion hipodensa hepatica sin cambios respecto a examenes previos.